TOMOGRAFÍA COMPUTADA DE TÓRAX
ANTECEDENTES CLÍNICOS: Tos en estudio.
DESCRIPCIÓN DE HALLAZGOS: Tráquea y bronquios permeables, de calibre normal. Enfisema de predominio centrolobulillar mayor en la región media y superiores de ambos pulmones. No se observan focos de condensación ni nódulos sospechosos. Densidades lineales de aspecto atelectásico bibasal. Superficies pleurales normales, sin derrame. Grandes vasos del mediastino trayecto y calibre conservado. Placas de calcio en la pared aórtica y en el territorio de la coronaria izquierda. Corazón de tamaño normal. Linfonodos hiliares y mediastínicos sin alteraciones. Glándula tiroidea levemente aumentada de tamaño y de estructura heterogénea. No se identifican lesiones óseas.
IMPRESIÓN: Enfisema pulmonar. Aterosclerosis aórtica y coronaria. Bocio leve.